HALLAZGOS: Artefacto por movimiento respiratorio y cardíaco. Buena opacificación de la arteria pulmonar y sus ramas. No se observa defectos de llene en el árbol arterial pulmonar compatibles con trombos. Tronco de la arteria pulmonar de 29 mm de diámetro. Cardiomegalia, a expensas de las 4 cámaras, con relación VD/VI < 1. Restantes grandes vasos mediastínicos de calibre y trayecto conservados. Linfonodos paratraqueales derechos de hasta 9 mm y supraclaviculares izquierdos de hasta 6 mm. Superficies pleurales y pericardio sin alteraciones. No se observa derrame. Tubo traqueal en posición baja, a nivel de la carina. Árbol traqueo-bronquial principal permeable. Atelectasias parciales bibasales, en segmento apical del LSD, en segmento apicoposterior y lingular del lóbulo superior izquierdo. Sonda enteral con extremo distal en cavidad gástrica. Pequeña hernia hiatal por deslizamiento. Esqueleto torácico sin lesiones traumáticas ni infiltrativas evidentes.
IMPRESIÓN: Examen sin evidencias de tromboembolismo pulmonar. Atelectasias bilaterales. Tubo traqueal en posición baja. Cardiomegalia.